TC de tórax

Hallazgos:
Árbol tráqueo-bronquial principal permeable. Grandes vasos mediastínicos de trayecto y calibre normal. Pulmones bien insuflados, sin imágenes de condensación. Nódulo subpleural en el segmento posterior del lóbulo superior derecho de 6 mm. posiblemente un linfonodo. Pequeña atelectasia basal derecha. No se observa derrame pleural. No se observa linfonodos mediastínicos aumentados de tamaño. Corazón de tamaño normal.

Impresión diagnóstica:
Pequeño nódulo subpleural, posiblemente un linfonodo, estable.